TOMOGRAFÍA COMPUTADA DE TÓRAX

DESCRIPCIÓN DE HALLAZGOS:
Vía aérea principal permeable. Derrame pleural bilateral que ha aumentado en su cuantía, con densidad cercana al agua, con atelectasia pasiva de los lóbulos inferiores. No se observa engrosamiento pleural asociado. No se observa focos de condensación ni nódulos sospechosos. Corazón de tamaño normal. Calcificación severa de la válvula aórtica. Pericardio sin alteraciones. Grandes vasos mediastínicos de trayecto normal. Aneurisma de la aorta ascendente, mide 45 mm. No se observa linfonodos aumentados de tamaño. Catéter venoso derecho con extremo distal en vena cava superior. Espondilosis dorsal leve. No se observa lesiones óseas infiltrativas.

IMPRESIÓN DIAGNÓSTICA:
Derrame pleural bilateral moderado-severo, que ha ido aumentando respecto a estudio previo. Aneurisma de aorta ascendente, esclerosis calcificada severa de la válvula aórtica.